Descripción de hallazgos:
Árbol traqueo-bronquial principal permeable. Leve engrosamiento del intersticio peribroncovascular más acentuado en la língula, LID y LM. Nódulos pulmonares bilaterales, mal definidos, la mayoría de ellos en situación peribroncovascular. Los de mayor tamaño se encuentran la língula (imagen 193) de 8 mm de diámetro, en el LM de 6 mm de diámetro aproximadamente (imágenes 208 y 197) y en relación a la cisura en el LII de 7 mm de diámetro (imagen 219). No se observa focos de condensación. Atelectasia casi completa del LM, sin lesiones endobronquiales visibles. Superficies pleurales y pericardio sin alteraciones. Corazón de tamaño normal. Grandes vasos mediastínicos de trayecto y calibre normales el tronco de la arteria pulmonar mide hasta 28 mm de diámetro. No se observan linfonodos mediastínicos aumentados de tamaño. Esqueleto torácico sin lesiones traumáticas ni infiltrativas evidentes. Reservorio de quimioterapia en la región pectoral izquierda con extremo distal del catéter en la VCS.

Impresión:
Atelectasia casi completa de lóbulo medio. Engrosamiento peribroncovascular y nódulos pulmonares bilaterales mal definidos que dado los antecedentes del paciente, pueden corresponder a lesiones residuales de un sarcoma de Kaposi.